TC de tórax

Descripción de hallazgos:
Examen limitado por artefacto de movimiento respiratorio, especialmente en las bases. Árbol tráqueo-bronquial principal permeable. Se ha retirado el tubo endotraqueal. No se observa imágenes de condensación. Han aparecido áreas de vidrio esmerilado peribroncovasculares en los lóbulos superiores y leve engrosamiento septal liso y del intersticio axial. Atelectasia completa del lóbulo inferior derecho y parcial del lóbulo inferior izquierdo. Derrame pleural bilateral mayor a derecha, de menor cuantía en comparación a estudio previo. Pequeño quiste aéreo subpleural de 6 mm en el lóbulo superior derecho, sin cambios. Superficie pericárdica sin alteraciones. Grandes vasos mediastínicos de trayecto y calibre normal. El tronco de la arteria pulmonar mide 29 mm de diámetro. Corazón de tamaño normal. Pequeñas adenopatías prevasculares derechas, paraaórticas, paracardíaca derecha y en cadena mamaria interna derecha de hasta 11 mm. No se observa lesiones óseas traumáticas ni destructivas. Catéteres venosos yugulares extremos distales en vena cava superior y de vidrio cutáneo derecho con extremo en aurícula derecha. Bocio tiroideo con nódulos hipodensos, sin cambios.

Impresión:
Algunos signos de edema pulmonar. Derrame pleural bilateral mayor derecha, de menor cuantía. Atelectasia de lóbulos inferiores. Adenopatías mediastínicas. Bocio nodular.